TC de tórax
Hallazgos: Árbol tráqueo-bronquial principal permeable. Pequeño traqueocele posterior. Aorta ascendente de 27 mm de diámetro, aorta descendente de 20 mm de diámetro, tronco de la arteria pulmonar de 22 mm de diámetro. Todos los valores en rango normal. Derrame pleural izquierdo masivo que no impresiona estar loculado. Engrosamiento pleural de contorno liso. Atelectasia completa del lóbulo inferior izquierdo y de la língula Superficie pleural del pulmón derecho sin alteraciones. Pericardio sin alteraciones. Desviación de estructuras mediastínicas hacia el lado derecho. Linfonodos mediastínicos de tamaño normal. Adenopatías en la cadena mamaria interna izquierda de hasta 8 mm. Corazón de tamaño normal. Sin lesiones óseas.
Impresión: Derrame pleural masivo izquierdo. Adenopatías de la cadena mamaria interna izquierda Atelectasia pasiva en el lóbulo inferior izquierdo y la língula.